TC de tórax
Hallazgos: Tráquea y bronquios principales permeables. Pulmones de volumen y arquitectura normal, sin áreas de consolidación ni signos de compromiso intersticial. En el segmento basal antero-medial del lóbulo inferior izquierdo hay un nódulo adosado a la pleura, de 5 mm. (imagen 131). No hay adenopatías mediastínicas, corazón ni grandes vasos de calibre y trayecto normales. Calcificaciones del arco aórtico. Tiroides aumentada de tamaño de aspecto nodular.
Impresión: No hay evidencia de diseminación torácica de primario conocido. Bocio nodular. Nódulo pulmonar del lóbulo inferior izquierdo sugerente de un linfonodo.